Hallazgos:
Se obtuvo buena representación del tronco y las ramas de la arteria pulmonar. Defectos de llene en arterias segmentarias para el lóbulo superior e inferior derecho compatibles con trombo Calibre del tronco de la arteria pulmonar alcanza hasta 28 mm. La relación entre el diámetro del ventrículo derecho y ventrículo izquierdo es menor a 1. No se observa derrame pericárdico ni derrame pleural. A nivel del parénquima pulmonar no se observan focos de condensación. Aorta de trayecto calibre conservado, con algunas placas de ateroma calcificadas escasas en su pared. Ateromatosis cálcica de arterias coronarias. Dos nódulo hipodenso paravertebrales izquierdos, uno de 10 mm y otro de 28 mm., a la altura de D3 y D12 respectivamente.

Impresión diagnóstica:
Hallazgos compatibles con tromboembolismo pulmonar. Leve ateromatosis aórtica. Aterosclerosis coronaria. Nódulos paravertebrales izquierdos, cuyo estudio se sugiere complementar con RM